Informe de TC de tórax

Descripción de hallazgos:
Prótesis biológica de la válvula aórtica, y recambio por tubo de la aorta ascendente, sin evidencias de complicación. Puente aortocoronario para la CD, permeable, cursa adherido a la cara posterior del esternón. Arco aórtico de calibre normal, sin alteraciones parietales. Troncos supraaórticos permeables. Aorta descendente torácica con ateroma leve, sin otras alteraciones parietales, en especial no observo signos de disección, ni hematoma intramural. Arteria pulmonar de calibre normal. No se demostró imagen de tromboembolismo pulmonar. El mediastino no se encontró colecciones ni burbujas de gas. Esternotomía con sutura de alambre, congruentes sin evidencia de osteólisis. En el esqueleto torácico no observo lesiones destructivas. Fracturas con consolidación parcial del primer arco costal lateral y la cabeza de la segunda costillas izquierdas.

Impresión:
Control de recambio valvular y de la aorta ascendente sin evidencia de complicación. Puente aortocoronario permeable. Fracturas costales altas izquierdas no recientes.